TC de tórax

Hallazgos:
Árbol traqueo-bronquial principal permeable. Mínima dilatación bronquiolar bibasal. Leve enfisema pulmonar paraseptal y trazas de enfisema centroacinar. Bandas atelectásicas en segmento anterior del lóbulo superior derecho y língula. Nódulo sólido pericisural mayor derecho de 6 mm (132) y otro de 7 mm a izquierda (139), compatibles con linfonodos. No se observa nódulos sospechosos. Superficie pleural y pericardio sin alteraciones. Corazón de tamaño normal. Grandes vasos mediastínicos de calibre y trayecto conservado. Algunas calcificaciones parietales del arco aórtico y aorta descendente. No se observa adenopatías mediastínicas. Esqueleto torácico sin lesiones infiltrativas evidentes. Espondilosis y cifosis dorsal. Pequeños nódulos tiroideos. Hernia hiatal por deslizamiento.

Impresión:
Hernia hiatal. Ateromatosis aórtica. Mínimo enfisema pulmonar.